INFORME DE TC DE TÓRAX

HALLAZGOS:
Examen técnicamente adecuado, con buena opacificación de la arteria pulmonar y sus ramas. Defecto de llene central, asociado a dilatación vascular en ramas subsegmentarias basales posteriores y basales laterales derechas. Tronco de la arteria pulmonar de 30 mm de diámetro. Corazón de tamaño normal, con relación VD/VI < 1. Mínimo derrame pericárdico. Aorta permeable, de calibre normal, con calcificaciones parietales. Masa mal definida en el lóbulo inferior izquierdo, que estenosa el bronquio para ese lóbulo y amputa los de los segmentos basales. Existe obstrucción además del bronquio de la língula, con atelectasia de este lóbulo. Nódulos de 24, 9 y 10 mm en el segmento superior del lóbulo inferior derecho, en el lóbulo medio y en el segmento basal anterior derecho, respectivamente. Adenopatías mediastínicas a nivel paratraqueal derecho, paratraqueal izquierdo y subcarinal, esta última de 32 mm de diámetro mayor. Adenopatías hiliares bilaterales, de hasta 20 mm de diámetro mayor a izquierda. Moderado derrame pleural izquierdo y leve a derecha. Esqueleto torácico sin lesiones traumáticas o destructivas evidentes. Tubo orotraqueal a 3,5 cm de la carina. Catéter venoso yugular derecho con extremo en vena cava superior. Sonda enteral con extremo en estómago

IMPRESIÓN:
Tromboembolismo pulmonar subsegmentario basal derecho. Dilatación de la arteria pulmonar, que puede estar en contexto de hipertensión pulmonar. Masa pulmonar izquierda de aspecto neoplásico, asociado a nódulos pulmonares contralaterales que pueden corresponder a implantes secundarios. Adenopatías hiliares bilaterales y mediastínicas. Atelectasia de la língula. Derrame pleural bilateral mayor a izquierda. Mínimo derrame pericárdico. Ateromatosis aórtica.